TOMOGRAFÍA COMPUTADA DE TÓRAX

DESCRIPCIÓN DE HALLAZGOS:
Tráquea y bronquios principales permeables. Contenido en bronquios segmentarios posterior y lateral del lóbulo inferior izquierdo sugerente de impactación mucosa. Atelectasia de los segmentos basales del lóbulo inferior izquierdo y atelectasias subsegmentarias en lóbulo inferior derecho y lóbulo medio, no se observa focos de consolidación ni lesiones pulmonares cavitadas. No hay derrame pleural ni pericárdico. Corazón aumentado de tamaño, válvula protésica mitral. Aorta torácica de calibre normal con calcificación leve. Arteria pulmonar aumentada de calibre, hasta 30 mm. Incremento difuso de la densidad del tejido adiposo celular subcutáneo y mediastínico sugerente de edema generalizado. Múltiples fracturas flexo compresivas de la columna dorsal y lumbar, ya conocidas.

IMPRESIÓN:
Atelectasias en ambos lóbulos inferiores y lóbulos medios, a nivel del lóbulo inferior izquierdo esta asociada a imagen de impactación mucosa bronquial. Fracturas flexo compresivas vertebrales. Válvula protésica mitral. Edema generalizado.